Hallazgos: Examen técnicamente adecuado, con buena opacificación de la arteria pulmonar y sus ramas. No se observa defectos de llene en el árbol arterial pulmonar compatibles con trombos. Tronco de la arteria pulmonar de 26 mm de diámetro. Cámaras cardiacas de tamaño conservado, con relación VD/VI < 1. No se observa derrame pericárdico. Imagen nodular ovalada en el tejido adiposo epipericárdico, adyacente a la región apical del VI, de 19 mm, con densidad central de tejido adiposo y realce periférico, que impresiona corresponder a un foco antiguo de necrosis grasa. Restantes vasos mediastínicos sin alteraciones. No se observa linfonodos mediastínicos aumentados de tamaño. Superficies pleurales y pericardio sin alteraciones. Árbol traqueo-bronquial principal permeable. El bronquio para el segmento apical del lóbulo superior Se origina a nivel del nacimiento del bronquio fuente derecho, tiene un diámetro de 6 mm. Pulmones adecuadamente insuflados, sin imágenes de condensación ni nódulos sospechosos. Leve enfisema paraseptal. Esqueleto torácico sin lesiones traumáticas ni infiltrativas evidentes.
Impresión diagnóstica: Examen sin evidencias de tromboembolismo pulmonar. Leve enfisema pulmonar.